TC de tórax
Hallazgos: Árbol tráqueo-bronquial principal permeable. Grandes vasos mediastínicos de trayecto y calibre normal. Pulmones bien insuflados, se visualizan múltiples opacidades nódulares, en vidrio esmerilado, que siguen el recorrido de la cisura mayor derecha, la mayor de ellas mide 6 mm. Atelectasia basal izquierda. Derrame pleural moderado a izquierda y laminar a derecha. No se observa linfonodos mediastínicos aumentados de tamaño. Corazón de tamaño normal. Hernia hiatal que contiene liquido ascitico. Derrame pericardico leve. Adenopatia paracardiaca anterior de 8 mm.
Impresión: Múltiples nódulos cisurales a derecha. Derrame pleural moderado a izquierda y laminar a derecha, y derrame pericardico leve. Atelectasia basal izquierda. Adenopatia paracardiaca.